TC de tórax

Antecedentes clínicos:
Nódulo subpleural basal derecho.

Hallazgos:
Bronquio traqueal derecho para el segmento apical. No se observan focos de condensación. Nódulo subpleural basal derecho de 4 mm, homogéneo y sin calcificaciones (imagen 262). Nódulo de 5 mm en el lóbulo superior derecho, ovalado y bien delimitado (imagen 163). Superficies pleurales normales. Aorta torácica y arteria pulmonar de calibre conservado. Interrupción de la vena cava inferior como variante con dilatación compensatoria del sistema ácigos. Corazón de tamaño normal. Linfonodos hiliares y mediastínicos de tamaño normal. Bocio leve. Estructura ósea sin lesiones destructivas o infiltrativas.

Impresión:
Pequeños nódulos pulmonares derechos inespecíficos.